Tomografía computada de tórax
Descripción de hallazgos: Árbol traqueo-bronquial principal permeable. Discreto engrosamiento de las paredes bronquiales. Condensación atelectásica basal izquierda. Atelectasias subsegmentarias bi basales. Tenue foco de vidrio esmerilado en el segmento anterior del LSD (imagen 86), posiblemente de origen inflamatorio-infeccioso. Nódulo pulmonar sólido en el segmento apical de LSD, mide 5 mm (imagen 62). No se observan otros nodulos mayores de 4 mm. No se observa derrame pleural. Pericardio sin alteraciones. Corazón de tamaño normal. Ateromatosis de arterias coronarias. Grandes vasos mediastínicos de trayecto y calibre normales. Ateromatosis cálcica de aorta. Adenopatias mediastinicas paratraqueales superiores e inferiores bilaterales, subcarinales, prevasculares y para-aorticas de hasta 11 mm. Adenopatias hiliares bilaterales y cervicales inferiores. Esqueleto torácico sin lesiones traumáticas ni infiltrativas evidentes.
Impresión: Discreto engrosamiento de las paredes bronquiales reflejando enfermedad de la vía aérea. Pequeño foco de vidrio esmerilado en el lóbulo superior derecho que impresiona de origen inflamatorio-infeccioso. Condensación atelectásica basal izquierda. Nódulo pulmonar sólido derecho de naturaleza indeterminada. Ateromatosis aorto-coronaria. Adenopatías inespecíficas.